INFORME DE TC DE TÓRAX

HALLAZGOS:
Tráquea y bronquios principales permeables. Corazón de tamaño normal. Aorta ascendente y descendente de calibre normal. Se observa leve aumento de calibre de la arteria pulmonar que mide 3.1 cm a nivel del tronco. No se observan adenopatías mediastínicas ni hiliares. Pulmones bien insuflados. Se observan numerosos nódulos de distribución difusa aleatoria de ambos pulmones, los de mayor tamaño de 5 mm en el segmento posterior del lóbulo superior derecho y de 4 mm en el segmento ápico posterior del lóbulo superior izquierdo, no visualizados en examen previo. No se observan focos de condensación ni derrame pleural.

IMPRESIÓN:
Pequeños nódulos pulmonares bilaterales, que podrían corresponder a manifestación de su enfermedad de base. No se observa signos sugerentes de aspergillosis invasiva.